Hallazgos: Tejido tímico de tamaño normal para la edad, con un espesor de 7 mm. Árbol traqueo bronquial principal permeable. Parénquima pulmonar de estructura conservada, sin focos de condensación ni nódulos pulmonares mayores a 3 mm. Superficies pleurales sin alteraciones. Grandes vasos mediastínicos sin alteraciones. Corazón de tamaño normal. Pericardio sin alteraciones. Linfonodos mediastínicos de tamaño normal. Esqueleto torácico sin alteraciones. En cortes abdominales se observa hígado aumentado de tamaño, con disminución de su densidad.
Impresión: Esteatosis hepática difusa.